Informe de TC de tórax
Hallazgos: Arbol traqueo-bronquial principal permeable. Engrosamiento leve de la vía aérea. Leve enfisema. Pequeños nódulos pulmonares inferiores a 4 mm. bilaterales, inespecificos. Pleura y pericardio sin alteraciones. Corazón de tamaño conservado. Grandes vasos mediastínicos de calibre y trayecto conservados. El tronco de la arteria pulmonar mide 25 mm y la raíz de la aorta mide 32 mm. Placas ateromatosas a nivel del cayado aórtico, aorta descendente y arterias coronarias, algunas de ellas calcificadas. Se observan linfonodos aumentados de tamaño. No se observan lesiones óseas traumáticas ni destructivas.
Impresión diagnóstica: Mínimo enfisema. Pequeños nódulos pulmonares bilaterales, inespecíficos. Ateromatosis de la aorta, coronaria y vasos supraaórticos.